TC DE TÓRAX

HALLAZGOS:
Árbol traqueo-bronquial principal permeable. Pulmones adecuadamente insuflados, sin imágenes de condensación. Pequeño nódulo de 4 mm en segmento apicoposterior del lóbulo superior izquierdo (imagen 69). Pequeño nódulo de 3 mm en el segmento basal posterior del lóbulo inferior derecho (imagen 193). Superficies pleurales y pericardio sin alteraciones. Corazón de tamaño normal. Grandes vasos mediastínicos de trayecto y calibre normales. Estructuras vasculares dispuestas en "ovillo" en la porción periférica del segmento basal anteromedial del lóbulo inferior izquierdo, sugerentes de pequeña malformación vascular. Linfonodos mediastínicos paratraqueales inferiores y linfonodos hiliares derechos de hasta 11 mm. Esqueleto torácico sin lesiones traumáticas ni infiltrativas evidentes.

IMPRESIÓN:
Pequeños nódulos pulmonares bilaterales de naturaleza indeterminada. Adenopatías mediastínicas e hiliares derechas.